Informe de TC de tórax
Hallazgos: Tráquea y bronquios principales permeables. La tráquea mantiene calibre normal, existiendo una discreta irregularidad en su pared lateral derecha a nivel de su tercio medio y abombamiento de la pared posterior, lo que impresiona estar dado por una adquisición en espiración. Hay un extenso proceso inflamatorio caracterizado por presencia de burbujas de gas, aumento de la densidad del tejido adiposo, que compromete la región peritiroídea, y el mediastino paratraqueal superior e inferior, sin observarse una colección propiamente tal. Elementos radioopacos en la región paraesofágica izquierda e infratiroídea derecha. Hay un drenaje quirúrgico que se exterioriza por el cuello paramediano izquierdo. Aorta y arterias coronarias con abundantes calcificaciones. Arteria pulmonar de calibre normal. Corazón de tamaño normal. No observo derrame pericárdico. Derrame pleural derecho laminar. No observo derrame pleural izquierdo. Pulmones poco insuflados, existiendo bandas densas de aspecto atelectásico en ambos lóbulos inferiores y el lóbulo medio, no observo áreas de condensación.
Impresión diagnóstica: Extenso proceso inflamatorio de la región cervical inferior y del mediastino, sin formación de una colección y que puede estar en el contexto post quirúrgico. Ateromatosis aorto-coronaria. Fenómenos atelectásicos pulmonares bibasales.